Informe de TC de tórax

Hallazgos:
Tráquea y bronquios principales permeables. Derrame pleural bilateral severo, con densidad cercana al agua, sin evidencia de loculación en este estudio no contrastado, hay algunas calcificaciones en los planos pleural en ambos vértices pulmonares. El derrame descrito determina atelectasia pasiva en la región posterior de ambos campos pulmonares. El resto del parénquima pulmonar es de valoración limitada por presencia de artefactos de movimiento respiratorio, en estas condiciones se identifica una opacidad focal periférica en el lóbulo superior izquierdo, que impresiona corresponder a un foco de consolidación y escasas bulas. Aorta torácica ampliamente calcificada, no dilatada. Corazón levemente aumentado de tamaño. No hay derrame pericárdico. Esófago torácico de características tomográficas normales. Adenopatías paratraqueales inferiores y subcarinales de hasta 10 mm. Vía venosa central derecha con extremo distal en vena cava superior.

Impresión diagnóstica:
Derrame pleural severo bilateral, condensación atelectásica de ambos lóbulos inferiores. Pequeño foco de consolidación periférico en el lóbulo superior izquierdo. Extensa ateromatosis cálcica de la aorta. Calcificación pleural lineal en los vértices pulmonares.